TOMOGRAFÍA COMPUTADA DE TÓRAX
HALLAZGOS: Árbol traqueo-bronquial principal permeable. Leve engrosamiento bronquial bilateral No se observa imágenes de condensación ni nódulos pulmonares sospechosos. algunas opacidades nodulares centrolobulillares en la base del hemitórax derecho. Enfisema centrolobulillar y paraseptal mayor en lóbulos superiores. Superficies pleurales y pericardio sin alteraciones. Corazón de tamaño normal. Ateromatosis coronaria. Grandes vasos mediastínicos de trayecto y calibre normales. Arteria vertebral izquierda nace directamente del arco aórtico, como variante anatómica. Ateromatosis aortica leve. Cambios mediastínicos levemente prominente, no mayores de 10 mm. Linfonodo axilar derecho de 8 mm. Esqueleto torácico sin lesiones traumáticas ni infiltrativas evidentes. En la mama izquierda se observa un área de leve mayor densidad y de contorno nodular que posiblemente corresponde a la lesión neoplásica conocida.
IMPRESIÓN DIAGNÓSTICA: Enfisema pulmonar. Ateromatosis aorto-coronaria.